HALLAZGOS:
Vía aérea principal permeable. No se observan imágenes de condensación. En el sector paravertebral del lóbulo inferior derecho se observa una banda parenquimatosa densa asociada a dilatación y distorsión de bronquios subsegmentarios y tracción del esófago, que no revierte en posición prono. No se observa derrame pleural. Grandes vasos mediastínicos de trayecto y calibre conservados. Corazón de tamaño normal. No se observan linfonodos mediastínicos mayores de 10 mm. Clips quirúrgicos en mama derecha.

IMPRESIÓN:
Lesión de aspecto cicatricial en el lóbulo inferior derecho. Se sugiere controlar.